Tomografía computada de tórax
Hallazgos: Árbol traqueo-bronquial principal permeable. Pulmones sin imágenes de condensación ni nódulos sospechosos. Pequeños nódulos calcificados derechos, benignos. Atelectasias subsegmentarias en los lóbulos inferiores y língula. Derrame pleural laminar bilateral. Leve derrame pericárdico. Corazón levemente aumentado de tamaño. Ateromatosis cálcica de arterias coronarias. Grandes vasos mediastínicos de trayecto y calibre normales. Ateromatosis cálcica en la raíz aórtica, arco aórtico, aorta descendente y troncos supraaórticos. No se observa linfonodos mediastínicos, hiliares ni axilares aumentados de tamaño. Nódulo hipodenso tiroideo derecho de 10 mm. Esqueleto torácico sin lesiones traumáticas ni destructivas. Focos escleróticos en tercer cuerpo vertebral dorsal y séptimo arco costal anterior derecho, inespecíficos, posiblemente focos de enostosis.
Impresión diagnóstica: Leve derrame pericárdico y derrame pleural laminar bilateral. Ateromatosis cálcica aortocoronaria y de vasos supraaórticos. Pequeño nódulo tiroideo derecho.